TOMOGRAFÍA COMPUTADA DE TÓRAX
HALLAZGOS: Tráquea y bronquios principales permeables y de calibre normal. Opacidades lineales de aspecto atelectásico basal bilateral. Nódulo de 4 mm en el segmento posterior del lóbulo inferior derecho. Nódulo de 2 mm en el segmento superior del lóbulo inferior derecho. Nódulo de 5 mm en el segmento anterior del lóbulo inferior derecho. Nódulo de 5 mm en el segmento superior del lóbulo inferior izquierdo. Lesión nodular calcificada en la base del pulmón derecho, sin significado patológico, de 8 mm. Bronquiectasias en el segmento lateral del lóbulo medio, cilíndricas y quísticas. No se observa derrame pleural. Grandes vasos de configuración y calibre conservado. Ateromatosis aórtica y de arterias coronarias. Corazón de tamaño normal. No se observan linfonodos hiliares o mediastínicos aumentados de tamaño. Glándulas suprarrenales normales.
IMPRESIÓN: Nódulos pulmonares de aspecto tomográfico indeterminado. Bronquiectasias en el lóbulo medio. Ateromatosis aórtica y de arterias coronarias.